HALLAZGOS:
Árbol tráqueo-bronquial principal permeable. Estabilidad en tamaño de la masa pulmonar ubicada en los segmentos basal anterior y basal lateral del LID respecto de estudio previo. Aumento de tamaño de los nódulos pulmonares bilaterales. A modo de ejemplo, el nódulo del segmento anterior del LSI que medía 2 mm, ahora mide 4 mm (imagen 80), y el nódulo del segmento posterior del LSD que antes medía 3 mm, ahora mide 5 mm (imagen 54). Persiste el derrame pleural derecho de similar cuantía. De cambios secundarios a pleurodesis. No se observa derrame pleural a izquierda. Corazón de tamaño normal. Pericardio sin alteraciones. Grandes vasos mediastínicos de trayecto y calibre normales. Tronco de la arteria pulmonar de calibre normal. No se observa linfonodos mediastínicos aumentados de tamaño. Compromiso óseo osteoblástico en la totalidad de los cuerpos vertebrales, en el esternón, en costillas en forma bilateral y en la cabeza de ambos húmeros, sin cambios. Fractura del aspecto posterior de la séptima costilla izquierda, con signos de consolidación. Reservorio de quimioterapia en la región pectoral derecha, con extremo distal en vena cava superior.

IMPRESIÓN DIAGNÓSTICA:
Leve aumento de tamaño de los nódulos pulmonares bilaterales. Estabilidad de tamaño de la masa pulmonar inferior derecha. Derrame pleural derecho, similar a estudio previo. Múltiples lesiones óseas compatibles con metástasis, sin cambios. Fractura costal posterior izquierda, conocida.